Informe de TC de tórax

Hallazgos:
Artefacto de movimiento. Aorta torácica permeable y de calibre normal. Leve engrosamiento asimétrico en el origen de la arteria subclavia izquierda y muy leve engrosamiento en la pared del tronco braquiocefálico derecho. Tronco de la arteria pulmonar de calibre normal. Corazón de tamaño conservado. Linfonodos mediastínicos e hiliares de tamaño normal. Vía aérea principal permeable. No se observa imágenes de condensación, neumotórax ni derrame pleural.

Impresión:
Signos de arteriopatía inflamatoria sospechosa de una Arteritis de Takayasu